Informe de TC de tórax

Hallazgos:
Árbol tráqueo-bronquial principal permeable. Pulmones poco insuflados, elevación de ambos hemidiafragmas. Se observa múltiples focos de condensación con broncograma aéreo distribuidos en parches en ambos campos pulmonares, en situación peribroncovascular y periferica. No se observa derrame pleural. Presencia de adenopatias mediastínicas en el espacio prevascular.e hiliares bilaterales, miden hasta 3 cm de diámetro mayor, no son confluentes y realzan de forma moderada y homogénea. Grandes vasos mediastínicos de trayecto y calibre normal. Corazón de tamaño normal.

Impresión:
Los hallazgos descritos plantean como primera posibilidad un cuadro linfoproliferativo.